TC de tórax
Hallazgos: Vía aérea central permeable. Parénquima pulmonar moderadamente insuflados, sin masas o áreas de condensación. Atelectasia parcial compresiva de ambos lóbulos inferiores mayor a la izquierda. Mínimo neumotórax izquierdo. Derrame pleural izquierdo de leve cuantía. Corazón de tamaño global conservado, vasos mediastínicos de calibre y configuración en límites normales. Reservorio en la pared torácica superior derecha con extremo del catéter en vena cava superior.
Impresión diagnóstica: Leve derrame pleural izquierdo. Mínimo neumotórax izquierdo. Fenómenos atelectásicos de bases pulmonares.